Informe de TC de tórax

Hallazgos:
Nódulo sólido de 16 mm en la ubicación de la paratiroides inferior derecha. Tráquea y bronquios principales permeables, de calibre normal. Pulmones moderadamente insuflados. Aumento de la densidad con patrón reticular en la periferia de ambos lóbulos inferiores, asociado a bronquioloectasias. No se observan focos de condensación ni nódulos pulmonares. Mínimo derrame pleural bilateral. Grandes vasos de trayecto normal. La aorta ascendente presenta un diámetro de 35 mm, la descendente de 28 mm y el tronco de la arteria pulmonar de 23 mm. algunas calcificaciones parietales aórticas. Corazón de tamaño normal. No observan linfonodos aumentados de tamaño. Tiroides aumentada de tamaño, nodular.

Impresión:
Nódulo sugerente de adenoma paratifoideo derecho, se podría corroborar con cintigrafía. Patrón insterticial con escasos elementos de fibrosis, inespecifico. Ateromatosis aortica calcificada.